TC de tórax
Hallazgos: Examen adecuado, con buena opacificación de la arteria pulmonar y sus ramas, pero con artefacto de movimiento. No se observan defectos de llene en el árbol arterial pulmonar compatibles con trombos. Tronco de la arteria pulmonar de 33 mm de diámetro. Cámaras cardiacas de tamaño conservado, con relación VD/VI menor a 1. Placas de ateroma calcificadas en arterias coronarias. Grandes vasos mediastínicos de calibre conservados. Múltiples placas de ateroma calcificadas en aorta y en origen de vasos supraaórticos. Adenopatías paratraqueales inferiores derechas de hasta 12 mm. Leve derrame pleural bilateral. Árbol traqueo-bronquial principal permeable. Extensos focos de condensación multifocal asociados a opacidades en vidrio esmerilado con engrosamiento septal con apariencia de empedrado, que compromete todos los lóbulos pulmonares con predominio en lóbulos inferiores. En el esqueleto torácico no se observan lesiones óseas destructivas. Extensos cambios degenerativos dorsales. Hernia hiatal con ascenso de fondo gástrico.
Impresión: Examen sin evidencias de tromboembolismo pulmonar. Neumopatía multifocal, con hallazgos sugerentes de neumonía por COVID 19. Dilatación del tronco de la arteria pulmonar, sugerente de hipertensión pulmonar. Leve derrame pleural bilateral. Adenopatías paratraqueales inferiores derechas. Ateromatosis aórtica, coronaria y de vasos supraaórticos. Hernia hiatal.